Hallazgos: Árbol tráqueo-bronquial principal permeable. Grandes vasos mediastínicos de trayecto y calibre normal. Pulmones bien insuflados, sin imágenes evidentes de condensación. Nódulo de 4 mm. en el segmento anterior del LSD. Nódulo calcificado de 5 mm. en el segmento superior del LID. Nódulo de 4 mm. en el basal lateral del LII. Bandas atelectasicas bibasales. No se observa derrame pleural. Múltiples linfonodos axilares y mediastínicos menores de 10 mm. de diámetro menor. Corazón de tamaño normal. Dilatación de esófago toràcico, sin engrosamientos parietales.
Impresión diagnóstica: Sin evidencias de foco infeccioso pulmonar. Nódulos pulmonares bilaterales, de naturaleza indeterminada.